INFORME DE TC DE TÓRAX
DESCRIPCIÓN DE HALLAZGOS: Tronco arteria pulmonar y sus ramas con adecuado contraste. No se observan imágenes sugerentes de trombo. Tronco de arteria pulmonar dentro de límites normales. Relación VD/VI menor de 1 Árbol tráqueo-bronquial principal permeable. Se observa linfonodo subcarinal calcificado en relación a pared medial de bronquio intermedio de 8 mm de diámetro. Grandes vasos mediastínicos de trayecto y calibre normal. Aorta con calcificaciones parietales. Pulmones hipoinsuflados, sin sombras de condensación ni nódulos. Se observa derrame pleural laminar bilateral mayor a derecha. No se observa linfonodos mediastínicos aumentados de tamaño. Corazón de tamaño normal. Calcificaciones en arterias coronarias. Distension del esófago. Colelitiasis.
IMPRESIÓN DIAGNÓSTICA: Sin evidencias de TEP Derrame pleural bilateral Ateromatosis calcica aortica y coronaria. Colelitiasis.